Informe de TC de tórax
Hallazgos: Traquea y bronquios principales permeables y de calibre normal. En el parénquima pulmonar se observa signos de una enfermedad intersticial difusa caracterizada por opacidades lineales irregulares de predominio subpleural, bronquiectasias por tracción y panalización, mayor en las regiones inferiores de ambos pulmones. En los distintos cortes visualizados alternan áreas de leve reticulado con áreas de panalización y otras zonas de aspecto normal. No se observan nódulos, áreas de atrapamiento aéreo ni fibrosis central. Grandes vasos de configuración normal. Ateromatosis aórtica y de arterias coronarias. Calcificaciones en el anillo valvular mitral. No se observan linfonodos hiliares o mediastínicos aumentados de tamaño. Glándulas suprarrenales normales.
Impresión diagnóstica: Enfermedad pulmonar intersticial difusa con características de neumonia intersticial usual. Ateromatosis aórtica y de arterias coronarias.